TC de tórax
Hallazgos: Los nódulos pulmonares visualizados en examen anterior han aumentado significativamente de tamaño. Se definieron 5 de ellos de mayor tamaño, uno ubicado en el segmento superior del lóbulo inferior derecho de 10 mm (medía 5 mm)., otro en el segmento lateral del lóbulo inferior derecho de 1,4 cm. (medía 7 mm), y otro ubicado en el segmento anterior de este mismo lóbulo de 1,6 cm. (medía 8 mm) A izquierda se define un nódulo en la región apical de 9 mm. (medía 5 mm) y otro en la región inferior adyacente a la superficie pleural de 1,3 cm. (previamente sólo visible como una opacidad nodular) No se observa derrame pleural. Grandes vasos de configuración y calibre conservado. Corazón de tamaño normal. En íntimo contacto con el ápice ventricular izquierdo se observa una masa de 3,4 x 1,8 cm. con densidad de partes blandas en su interior asociado a leve derrame pericárdico. No se observa linfonodos hiliares o mediastínicos aumentados de tamaño. Glándulas suprarrenales normales. En la 6° vértebra dorsal se observa una lesión lítica de aspecto metastásico que mide 1,4 cm. Fractura costal izquierda consolidada.
Impresión diagnóstica: Aumento de tamaño de los nódulos pulmonares visualizados en estudio previo. Metástasis en la pared del ventrículo izquierdo asociado a leve derrame pericárdico. Lesión lítica de columna dorsal de aspecto metastásico.